TC de tórax

Hallazgos:
Vía aérea principal permeable. Resolución casi total de las opacidades centrolobulillares y de los focos de condensación, con persistencia de algunas opacidades en vidrio esmerilado en las bases, de menor extensión y densidad. Similar magnitud de las trazas de enfisema centrolobulillar y paraseptal leve en lóbulos superiores y foco de enfisema paraseptal confluente en el lóbulo medio. En adquisición en prono se observa un fino retículo periférico, con escasas bronquiolectasias por tracción y leve respeto subpleural. No se observa nódulos pulmonares. Superficies pleurales y pericardio sin alteraciones. Corazón de tamaño normal. Leve dilatación de la aorta ascendente hasta 41 mm. Restantes vasos mediastínicos de calibre y trayecto normales. No se observa adenopatías hiliares ni mediastínicas. Esqueleto torácico sin lesiones de carácter destructivo. Anastomosis esófago enteral. No se observa masas adyacentes. Lesión focal hipodensa hepática sin cambios.

Impresión:
Resolución casi completa del compromiso centrolobulillar y de los focos de condensación bilaterales. Signos de enfermedad pulmonar intersticial con escasos elementos de fibrosis, con patrón indeterminado. Enfisema pulmonar. Leve dilatación de aorta ascendente.